TOMOGRAFÍA COMPUTADA DE TÓRAX
HALLAZGOS: Arbol traqueobronquial principal permeable. En parénquima pulmonar se ve compromiso difuso caracterizado por engrosamiento de septos interlobulillares y múltiples focos de aumento de la densidad en “vidrio esmerilado” de distribución difusa por ambos campos pulmonares, predominando en las bases. Hay un nódulo de 4 mm en el lóbulo superior izquierdo no calcificado. La aorta y la arteria pulmonar presentan calibre normal, y abundantes calcificaciones de la aorta torácica y las arterias coronarias. No hay derrame pericárdico. Corazón de tamaño normal. Derrame pleural bilateral. No se observa adenopatías mediastínicas.
IMPRESIÓN: El compromiso difuso descrito a nivel pulmonar probablemente esté en el contexto de edema . Leve derrame bilateral. Nódulo indeterminado del lóbulo superior izquierdo. Ateromatosis aorto-coronaria.